TC de tórax
Descripción de hallazgos: Vía aérea principal permeable. Algunas bronquiectasias cilíndricas en lóbulo medio y lóbulo inferior izquierdo. Bronquiectasia quística en el segmento superior del lóbulo inferior derecho. No se observa focos de condensación ni nódulos pulmonares sospechosos. Pequeños nódulos pulmonares bilaterales de distribución al azar, ninguno mayor a 5 mm. Atelectasias subsegmentarias basales izquierdas. No se observa derrame pleural. Pequeña adherencia pleural basal lateral izquierda. Grandes vasos mediastínicos permeables y de calibre normal. Calcificaciones parietales aórticas y en troncos supraaórticos. Corazón de tamaño normal. No se observa derrame pericárdico. Calcificaciones coronarias. No se identifica adenopatías mediastínicas ni hiliares. Fracturas de los arcos costales anteriores quinto, sexto y séptimo a derecha, con algunos signos de consolidación en evolución.
Impresión diagnóstica: Bronquiectasias bilaterales. Ateromatosis aortocoronaria. Fracturas costales derechas con signos de consolidación en evolución. Pequeños nódulos pulmonares bilaterales de naturaleza indeterminada.